Informe de TC de tórax
Hallazgos: Examen técnicamente adecuado, con buena opacificación de la arteria pulmonar y sus ramas. No se observan defectos de llene en el árbol arterial pulmonar compatibles con trombos. Tronco de la arteria pulmonar de 23 mm de diámetro. Cámaras cardiacas de tamaño conservado, con relación VD/VI < 1. Grandes vasos mediastínicos sin alteraciones. No se observan linfonodos mediastínicos aumentados de tamaño. Superficies pleurales y pericardio sin alteraciones. Árbol traqueo-bronquial principal permeable. No se observan focos de condensación. Los nódulos pulmonares han disminuido de tamaño. El nódulo de mayor tamaño en el lóbulo inferior derecho tiene contornos mal definidos en este control. Algunos de los nódulos se han cavitado. Esqueleto torácico sin lesiones. Reservorio de quimioterapia en región pectoral izquierdo con extremo distal en vena cava superior.
Impresión: Examen sin evidencias de tromboembolismo pulmonar o signos de sobrecarga derecha. Disminución de tamaño de nódulos pulmonares y cavitación de algunos de ellos secundario a tratamiento.